Tomografía computada de tórax

Descripción de hallazgos:
Vía aérea principal permeable. Persiste el engrosamiento pleural concéntrico y del intersticio peribroncovascular izquierdos. Ha aparecido una opacidad en vidrio esmerilado en el lóbulo inferior izquierdo, podría ser de naturaleza hipo ventilatoria. No se identifican nódulos pulmonares ni condensaciones en pulmón derecho. Corazón de tamaño normal. Persiste el engrosamiento pericárdico izquierdo, sin cambios. El nódulo mediastínico anterior parcialmente calcificado permanece sin cambios. El resto del examen no demuestra cambios significativos.

Impresión diagnóstica:
Extenso engrosamiento neoplásico pleural e intersticial izquierdo, sin variación significativa con respecto a examen previo.